TC de tórax
Hallazgos: Los pequeños nódulos y opacidades nodulares visibles en examen previo no presentan cambios de morfología ni tamaño. No han aparecido otros nódulos. No se observan focos de condensación. No se observa derrame pleural. Grandes vasos de trayecto y calibre conservado. Corazón de tamaño normal. Linfonodos hiliares y mediastínicos sin alteraciones.
Impresión diagnóstica: Pequeños nódulos pulmonares de naturaleza indeterminada sin cambios al comparar con estudio previo.